Informe de TC de tórax

Hallazgos:
Vía aérea principal permeable. No se observan focos de condensación. No han aparecido nódulos sospechosos. No se aprecia derrame pleural ni pericárdico. Corazón de tamaño normal. Grandes vasos mediastínicos permeables y de calibre normal. Ateromatosis aórtica. No se observan linfonodos mayores de 10 mm. No han aparecido lesiones óseas de aspecto agresivo. Reservorio de quimioterapia en región pectoral derecha con extremo distal de su catéter en vena cava superior. Cambios post gastrectomía total con esófago-yeyuno anastomosis sin masas.

Impresión:
Examen sin evidencia de diseminación torácica de primario conocido. Ateromatosis aórtica.